Tomografía computada de tórax

Hallazgos:
Vía aérea principal permeable. Pequeño traqueocele posterolateral derecho. No se observan focos de condensación. Pequeños nódulos pulmonares derechos menores de 4 mm en segmento posterior (imagen 120) y anterior del lóbulo superior derecho (imagen 130) y basal lateral del lóbulo inferior derecho (imagen 246). Superficies pleurales y pericardio sin alteraciones. Corazón de tamaño normal. Grandes vasos mediastínicos permeables y de calibre normal. Origen común de tronco braquiocefálico derecho de y carótida izquierda como variante. Pequeña dilatación aneurismática de vena tiroidea inferior, posterior a la vena innominada. No se observan linfonodos mediastínicos aumentados de tamaño. Linfonodo prominente de 5 mm epipericárdico derecho. Tampoco hay evidencia de lesiones óseas de aspecto agresivo. Cambios degenerativos multisegmentarios de la columna dorsal.

Impresión:
Pequeños nódulos pulmonares derechos, de naturaleza indeterminada.